Descripción de hallazgos:
Árbol tráqueo-bronquial principal permeable. Corazón y grandes vasos sin cambios. Derrame pleural derecho loculado moderado, ha aumentado respecto a estudio anterior. Signos de disminución de volumen en el lóbulo inferior derecho. Persiste en los controles desde el 30 de abril un foco de relleno alveolar en el segmento superior del LID con hipodensidad central redondeada de 20 mm de diámetro, que puede corresponder a una lesión nodular sólida. Sin derrame pleural izquierdo. No se observan linfonodos mediastínicos aumentados de tamaño. Nódulos tiroídeos bilaterales.

Impresión:
Aumento del derrame pleural derecho. Persistencia de una opacidad nodular en el segmento superior del LID sospechoso de una lesión neoplásica. Ateromatosis aórtica. Nódulos tiroídeos bilaterales.